Informe de TC de tórax
Hallazgos: Se compara con estudio del 1° de agosto de este año. Tubo traqueal bien posicionado. Arbol tráqueo bronquial permeable. Persiste atelectasia y condensación de ambos lóbulos inferiores, si bien ha aumentado el componente de consolidación especialmente en el lóbulo inferior derecho y segmento posterior del lóbulo superior. Persiste extenso engrosamiento de con densidad de partes blandas y realce tras la administración de medio de contraste que ocupa la cavidad pleural izquierda, espacio epi-pericárdico y se extiende hacia el abdomen. Mínimo derrame asociado. El derrame pleural derecho ha disminuido, el remanente se observa organizado con múltiples lóculos, y presenta nódulos murales. Adenopatías mediastínicas subcarinales paratraqueales superiores supra-aórticas y pre-vasculares que no han variado significativamente. No se observa derrame pericárdico, hay algunos implantes epi-pericárdicos, Corazón de tamaño normal. Arteria pulmonar permeable, de calibre normal. Aorta torácica de calibre conservado. Sonda enteral con extremo distal dirigido al abdomen . Vía venosa izquierda con su extremo distal insinuado en la vena cava superior. Múltiples lesiones óseas líticas en cuerpos vertebrales dorsales, costillas y esternón.
Impresión: Control de neoplasia renal diseminada con implantes secundarios pleurales, oseos y mediastínicos bilaterales. Consolidación de lóbulo inferiores y superior derecho mayor que en estudio previo. Disminución del derrame pleural derecho con encapsulamiento del derrame residual. Resto del estudio sin variaciones significativas.